TC de tórax

Hallazgos:
Árbol traqueo-bronquial principal permeable, con discreto engrosamiento de las paredes bronquiales bilaterales. Pulmones moderadamente insuflados, con extenso foco de condensación con broncograma aéreo, que compromete casi la totalidad del lóbulo superior derecho, extendiéndose hasta el plano cisural. Pequeños nódulos centrolobulillares periéricos de pedominio basal derecho, algunos de ellos con morfología de “arbol en brote” Superficies pleurales y pericardio sin alteraciones. Corazón de tamaño normal. Grandes vasos mediastínicos de trayecto y calibre normales. Múltiples adenopatías mediastínicas , de hasta 25mm a nivel subcarinal. Esqueleto torácico sin lesiones de aspecto agresivo. En porciones visibles de abdomen se identifica un pequeño nódulo suprarrenal izquierdo clacificado de 9mm.

Impresión diagnóstica:
Foco de condensación extenso del lóbulo superior derecho de aspecto infeccioso. Se sugiere controlar. Nódulo suprarrenal izquierdo de naturaleza indeterminada.